Tomografía computada de tórax
Hallazgos: Se logra adecuado contraste a nivel de arteria pulmonar y ramas segmentarias. No se observa defectos de llene sugerentes de trombos. Arteria pulmonar a nivel de la bifurcación de calibre normal. Cámaras cardiacas de tamaño normal, sin desviación de septo y con relación VD/VI menor a 1. Árbol tráqueo-bronquial principal permeable. Bronquiectasias apicales derechas y en segmento posterior de ambos lóbulos inferiores. Atelectasias bibasales. Mínimo neumotórax derecho. No se identifica neumotórax a izquierda. Aneurisma y disección de aorta toracoabdominal, sin cambios respecto a examen previo. Grandes vasos mediastínicos de trayecto y calibre normal. Pulmones bien insuflados, sin imágenes de condensación ni nódulos. No se observa derrame pleural. No se observa linfonodos mediastínicos aumentados de tamaño. Múltiples acuñamientos vertebrales dorsales. Acuñamiento con aplastamiento del cuerpo vertebral 76. Catéter tunelizado yugular izquierdo, con extremo en unión cavoatrial.
Impresión: Examen sin evidencias para tromboembolismo pulmonar. Mínimo neumotórax derecho. Bronquiectasias apicales derechas y en ambos segmentos posteriores de los lóbulos inferiores. Acuñamiento del cuerpo vertebral T-6, posiblemente secundario a una fractura por aplastamiento. Resto sin cambios significativos.